Informe de TC de tórax
Hallazgos: Vía aérea principal permeable. No se observa focos de condensación. Foco de vidrio esmerilado en la región medial del lóbulo inferior derecho,
Impresión: Pequeños nodulillos pulmonares de tres milímetros bilaterales. No se observa nódulos sospechosos. Superficie pleural lisa, sin derrame. Grandes vasos mediastínicos de calibre conservado. No se observa calcificaciones parietales aórticas significativas. Corazón de tamaño normal. Calcificaciones coronarias y stent en arteria DA. No se observa adenopatías. No se observa lesiones óseas destructivas. Nódulo cortical renal izquierdo de 12 mm, inespecífico. Hallazgos: Ateromatosis coronaria.